TC de tórax
Hallazgos: Extenso derrame pleural derecho. No se observa engrosamiento pleural. Condensación y disminución de volumen de los segmentos basales del lobulo inferior derecho, posiblemente por atelectasia pasiva secundaria al derrame. Pequeño nodulo subpleural de 3 mm en el segmento apicoposterior del lobulo superior izquierdo. Árbol tráqueo-bronquial principal permeable. Placas ateromatosas calcificadas en las paredes aorticas. No se observa linfonodos mediastínicos aumentados de tamaño. Corazón de tamaño normal. Cisura accesoria del cayado de la ácigos. Signos sugerentes de daño hepatico cronico. Abundante circulación colateral portosistémica. Colelitiasis. Ginecomastia.
Impresión diagnóstica: Derrame pleural derecho de gran cuantía. Atelectasia pasiva del lobulo inferior derecho. Pequeño nodulo de naturaleza indeterminada en el lobulo superior izquierdo. Signos de daño hepatico cronico. Colelitiasis.